TC de tórax
Antecedentes: CA de colon. Metástasis hepática y pulmonar resecada. Control. Se compara con tomografía de noviembre de 1016.
Descripción de hallazgos: Tráquea y bronquios permeables. Cambios quirúrgicos en el lóbulo superior derecho y lóbulo medio. No se observan nódulos residuales. Persiste un pequeño nódulo en el lóbulo inferior izquierdo de 4 mm, sin cambios al comparar con estudio anterior. No han aparecido nódulos sospechosos. Superficies pleurales normales. Aorta torácica y arteria pulmonar sin variaciones. Corazón de tamaño normal. Vía venosa con extremo en vena cava superior. Disminución de calibre del tronco venoso braquiocefálico izquierdo, sin cambios. No se observan lesiones óseas destructivas o infiltrativas.
Impresión diagnóstica: Cambios quirúrgicos en el pulmón derecho. Pequeño nódulo basal izquierdo sin variaciones.